Hallazgos:
Árbol tráqueo-bronquial principal permeable. Grandes vasos mediastínicos de trayecto y calibre normal. Calcificaciones aórticas y coronarias. Pulmones bien insuflados, sin imágenes de condensación ni nódulos. Nódulo de 2 mm en segmento basal lateral de LID, sin cambios No se observa derrame pleural. No se observa linfonodos mediastínicos aumentados de tamaño. Corazón de tamaño normal. No se observan imágenes sugerentes de trombos en este control. Nódulo tiroídeo en lóbulo izquierdo con un diámetro máximo de 2.3 cm, sin cambios.

Impresión diagnóstica:
Neoplasia de páncreas operado. Sin cambios significativos al comparar con exámenes previos